INFORME DE TC DE TÓRAX

HALLAZGOS:
Árbol tráqueo-bronquial principal permeable. Discreto engrosamiento parietal bronquial y algunas secreciones en bronquios principales. Masa sólida heterogénea en el hilio pulmonar derecho, con pequeñas áreas hipodensas, de contornos lobulados, mide aproximadamente 49 x 46 mm en su mayores dimensiones en el plano axial, desplaza y comprime la división superior del bronquio del LSI, amputa la rama lobar superior de la arteria pulmonar y la vena pulmonar superior izquierda, insinuándose en su lumen. Se asocia a disminución de volumen del lóbulo superior izquierda, el que presenta algunas opacidades nodulares periféricas y peribroncovasculares parcialmente delimitadas de hasta 10 mm y vidrio esmerilado con engrosamiento septal periférico. Opacidad triangular de base pleural en el segmento lingular. Mínimo enfisema pulmonar centrolobulillar. Adenopatía con centro hipodenso paraaórtica de 12 mm. Linfonodos paratraqueales bilaterales y subcarinales calcificadas. No se observa derrame pleural. Superficie pericárdica sin alteraciones. Corazón de tamaño normal. Grandes vasos mediastínicos de calibre normal y permeables, algo elongados. Ateromatosis calcificada aortocoronaria y de troncos supraaórticos. Esqueleto torácico sin lesiones destructivas ni infiltrativas evidentes. Tiroides levemente aumentada de tamaño con algunos nódulos hipodensos de hasta 14 mm y gruesas calcificaciones a derecha.

IMPRESIÓN DIAGNÓSTICA:
Masa del hilio pulmonar izquierdo de aspecto neoplásico, según lo descrito. Nódulos pulmonares del lóbulo superior izquierdo, que pueden ser de origen secundario. Engrosamiento septal y vidrio esmerilado del lóbulo superior izquierdo, que puede traducir edema o linfangitis. Opacidad triangular periférica del lóbulo superior izquierdo, pudiera corresponder a pequeño infarto pulmonar. Adenopatía paraaórtica izquierda. Mínimo enfisema pulmonar. Ateromatosis aortocoronaria y de troncos supraaórticos. Bocio nodular.